INFORME DE TC DE TÓRAX

DESCRIPCIÓN DE HALLAZGOS:
Vía aérea principal permeable. No se observa focos de condensación. Nódulo en vidrio esmerilado de 7 mm en el segmento posterior del lóbulo superior derecho. Imagen quística de 8 mm en el lóbulo inferior izquierdo. Tenues densidades irregulares en la periferia del lóbulo medio, língula y lóbulo inferior izquierdo. No se observa derrame pleural. Grandes vasos mediastínicos de calibre y trayecto conservado. Corazón de tamaño normal. Linfonodos mediastínicos de tamaño normal.

IMPRESIÓN DIAGNÓSTICA:
Nódulo pulmonar subsólido derecho. Se sugiere control en 3 meses.